Hallazgos: Árbol traqueobronquial principal permeable. Escasas secreciones en la tráquea. Persiste retículo periférico con bronquiectasias y bronquioloectasias por tracción con gradiente ápico basal y distribución heterogénea, de similar extensión. Áreas de panalización parcheadas, las que han progresado discretamente en las bases, especialmente a derecha. Se han resuelto las áreas de condensación, actualmente persiste tenue vidrio esmerilado en dichas zonas. No han aparecido nódulos pulmonares y en particular, se han resuelto los nódulos del lóbulo superior izquierdo. Granulomas calcificados bilaterales sin cambios. Enfisema pulmonar paraseptal y centrolobulillar leve sin cambios. Placas pleurales bilaterales calcificadas, de similar extensión. Sin derrame pleural. Corazón de tamaño normal, sin derrame pericárdico. Grandes vasos mediastínicos permeables.. Ateromatosis cálcica y no cálcica aórtica, de vasos supraaórticos y de arterias coronarias, con varias placas de superficie ulcerada en el arco y aorta descendente. Signos de trombosis antigua de vena braquiocefálica izquierda. Linfonodos prevasculares derechos de hasta 10 mm, sin cambios. Linfonodos hiliares y subcarinales han disminuido de tamaño. Marcapaso en hemitórax izquierdo con electrodos en orejuela derecha y tercio apical septal del VD. Sin lesiones óseas de aspecto agresivo. Dilatación de la vía biliar extrahepática y del conducto pancreático.
Impresión diagnóstica: Resolución de los focos de condensación derechos y de los nódulos pulmonares izquierdos. Enfisema y enfermedad pulmonar intersticial difusa fibrosante compatible con UIP, con signos de leve progresión. Enfermedad pleural bilateral por asbesto. Ateromatosis aortocoronaria.